TC de tórax

Hallazgos:
Vía aérea principal permeable. No se observa focos de condensación ni nódulos pulmonares mayores de 5 mm. Cambios de aspecto postquirúrgico del pulmón derecho. No se observa derrame pleural ni nódulos pleurales. Grandes vasos mediastínicos permeables y de calibre normal. Reservorio de quimioterapia pectoral derecho, con extremo distal catéter en VD. Corazón con discreto aumento de tamaño relativo de las cámaras derechas. No se observa derrame pericárdico. No se observa adenopatías. No se observa lesiones óseas infiltrativas. Defecto óseo en el borde lateral derecho del cuerpo vertebral de T1, de márgenes escleróticos, de aspecto no agresivo, sin cambios.

Impresión diagnóstica:
Sin evidencias de diseminación secundaria.